TC de tórax
Hallazgos: Árbol tráqueo-bronquial principal permeable. Grandes vasos mediastínicos de trayecto y calibre normal. Pulmones bien insuflados, sin imágenes de condensación. Se identifican los siguientes nódulos: En segmento superior de LID: 6 mm En segmento basal anterior de LID (subpleural): 3 mm. En segmento basal lateral de LID (subpleural): 2 mm. En segmento anterior de LSI: 2 mm En segmento lingular superior de LSI: 2 mm En segmento basal lateral de LII: 4 mm En segmento basal anteromedial LII (subpleural): 3 mm En segmento basal posterior de LII (subpleural): 3 mm No se observa derrame pleural. No se observa linfonodos mediastínicos aumentados de tamaño. Corazón de tamaño normal.
Impresión: Pequeños nódulos pulmonares de naturaleza indeterminada.